Hallazgos: Árbol traqueo-bronquial principal permeable. Disminución de volumen de ambos lóbulos inferiores. Extensa panalización subpleural bilateral, mayor hacia las bases, asociado a bronquiectasias y bronquiolectasias por tracción, compatibles con patrón de neumonía intersticial usual. Quiste aéreo subpleural de 27 milímetros en lóbulo superior derecho. No se observan focos de condensación, opacidades en vidrio esmerilado, derrame pleural ni neumotórax. Corazón de tamaño normal, calcificaciones en el plano valvular aórtico. Grandes vasos mediastínicos de calibre normal. El tronco de la arteria pulmonar mide 26 mm. Calcificaciones parietales del arco aórtico y vasos supraaórticos. Linfonodos mediastínicos e hiliares de hasta 8 mm. Se identifican además múltiples linfonodos cervicales y axilares. Placas de osteosíntesis en clavícula y húmero izquierdo. No se identifican otras lesiones óseas de aspecto agresivo. Pequeños granulomas calcificados esplénicos y hepático.
Impresión: Signos de fibrosis pulmonar, compatibles con UIP. Ateromatosis calcificada aórtica, de vasos supraaórticos y del plano valvular aórtico.